Informe de TC de tórax

Antecedentes:
Linfoma no Hodgkin. Control. Se compara con tomografía de agosto de 2017.

Hallazgos:
Tráquea y bronquios permeables. No se identifican focos de condensación ni nódulos mayores de 3 mm. No se observa derrame pleural. Pequeños engrosamientos pleurales bilaterales sin cambios. Aorta torácica y arteria pulmonar de calibre conservado. Corazón levemente aumentada tamaño a expensas de cavidad ventricular izquierda. Circulación colateral en la pared torácica y el mediastino por estenosis del tronco venoso braquiocefálico izquierdo. No se identifican adenopatías hiliares o mediastínicas. Estructura ósea sin lesiones destructivas o infiltrativas.

Impresión diagnóstica:
Examen sin hallazgos sugerentes de recidiva en el tórax.